TC DE TÓRAX

HALLAZGOS:
Severo neumomediastino, asociado a enfisema del tejido celular subcutáneo, que se extiende por la pared torácica anterior, axilas y asciende hacia la región cervical, ausente en estudio previo. Se identifica tubo traqueal con extremo distal a 40mm de la carina, y en relación a éste en su aspecto distal y en la pared posterior de la tráquea, se observa una aparente solución de continuidad traqueal. Se identifica leve hidroneumotórax derecho con un tubo pleural ingresando por línea axilar anterior subcostal, y extremo distal en aspecto superior y posterior del lóbulo superior derecho, segmento posterior, de menor cuantía respecto a examen previo. El pulmón derecho se encuentra reexpanido. Regiones de relleno alveolar y vidrio esmerilado en los segmentos anterior del lóbulo superior derecho, segmento medio del lóbulo medio y língula, de menor cuantía que estudio previo. Atelectasia basal posterior y lateral izquierda, ausente en estudio previo. Corazón de tamaño normal. No se observa derrame pericárdico. Vasos mediastínicos de calibre normal y permeables, con leve calcificación aórtica y coronaria. Dos catéter venosos centrales, ingresando por ambas yugulares, con sus extremos distales en la aurícula derecha.

IMPRESIÓN:
Marcado neumomediastino asociado a enfisema del tejido celular subcutáneo, no visible en estudio rpevio. Impresionan secundario a lesión traqueal. Leve hidroneumotórax derecho con tubo pleural ipsilateral, de menor cuantía respecto a examen previo. Múltiples focos de aspecto inflamatorio infeccioso bilaterales, de menor cuantía que estudio previo. Resto del examen sin cambios significativos.